Hallazgos: Árbol traqueo bronquial principal permeable. Se observa un foco de condensación pulmonar a nivel del segmento ápico posterior y en la periferia del anterior y língula del lóbulo superior izquierdo, asociado a disminución de volumen. En el aspecto posterior y basal del lóbulo inferior se observa también una condensación periférica, de aspecto atelectásico. Se evidencia engrosamiento del intersticio peribroncovascular y periférico inter e intralobulillar, con septos engrosados y múltiples pequeños nódulos de distribución perilinfática. Se observan varios pequeños nódulos de hasta 3 mm en el pulmón derecho. Moderado derrame pleural izquierdo. No se evidencia realce pleural tras la administración de contraste. Grandes vasos mediastínicos de calibre y trayecto conservado. Se evidencian algunas placas de ateroma calcificadas a nivel aórtico y en arterias coronarias. Cámaras cardíacas de adecuada amplitud. Leve cantidad de derrame pericárdico. Pequeño nódulo tiroídeo de 4 mm en lóbulo derecho. No se evidencian adenopatías mediastínicas ni hiliares.
Impresión: Condensación pulmonar en lóbulo superior izquierdo, asociado a moderado derrame pleural ipsi lateral que impresiona estar en el contexto neoplásico. Signos de linfangitis carcinomatosa Pequeños nódulos en el pulmón derecho de aspecto indeterminado. Leve derrame pericárdico. Ateromatosis cálcica aórtica y de arterias coronarias. Pequeño nódulo tiroídeo de aspecto indeterminado.